Hallazgos: Extenso neumomediastino superior y enfisema subcutáneo de predominio supraclavicular que se extiende por los espacios retrofaringeo y prevertebral hacia superior, que impresiona originarse en aspecto toráxico de la traquea en su pared posterior y en relación al cuff del tubo endotraqueal. Numerosos focos de condensación ubicados principalmente en porciones dependientes asociados a disminución de volumen de lóbulos inferiores y pequeños focos de condensación y vidrio esmerilado en segmentos anteriores de lóbulos superiores. Derrame pleural bilateral de carácter leva a moderado a izquierda. Corazón de tamaño normal. Vía venosa central ingresando por vena yugular interna derecha con su extremo distal en vena cava superior. Sonda enteral con su extremo distal en esófago distal. Hígado, páncreas, bazo, glándulas suprarrenales y riñones de tamaño conservado. Vesícula biliar distendida, con múltiples pequeños cálculos calcificados en su interior. Sutura metálica en colon sigmoides. Aorta con múltiples calcificaciones parietales. Hernia inguinal izquierda de predominio indirecto, sin signos de complicación.
Impresión: Extenso neumomediastino y enfisema subcutáneo supraclavicular que pudiese originarse en el aspecto posterior de la traquea intratoracica. Múltiples focos de condensación en ambos campos pulmonares que pudiesen corresponde a distres, sin poder descartar componente infeccioso de alguno de ellos. Derrame pleural bilateral. Colelitiasis. Ateromatosis calcica de la aorta. Hernia inguinal izquierda de predominio indirecto, sin signos de complicación.